INFORME DE TC DE TÓRAX
HALLAZGOS: Árbol tráqueo-bronquial principal permeable. Atelectasia cicatricial del lóbulo superior derecho con reemplazo del parénquima por múltiples bronquiectasias quísticas y varicosas, sin cambios. Opacidad apical izquierda de aspecto cicatricial, sin cambios. Bronquiectasias cilíndricas y varicosas bilaterales, de predominio en los lóbulos inferiores, asociadas a engrosamiento de las paredes bronquiales e impactación mucosa,algunas de ellas calcificadas, sin cambios respecto a estudio previo. Patrón de atenuación en mosaico de perfusión, sin variaciones. Opacidades nodulares de relleno alveolar de hasta 10 mm, bilateales, posiblemente en contexto inflamatorio-infeccioso. No se observa derrame pleural ni neumotórax. Corazón de tamaño normal. Pericardio sin alteraciones. Grandes vasos mediastínicos de trayecto normal. Tronco de la arteria pulmonar de 28 mm de diámetro. No se observa linfonodos mediastínicos aumentados de tamaño.
IMPRESIÓN: Opacidades nodulares de relleno alveolar bilaterales, no visibles en estudio previo, posiblemente en contexto inflamatorio-infeccioso. Bronquiectasias cilíndricas y varicosas bilaterales, asociado a impactación mucosa, sin cambios. Signos de bronquiolitis constrictiva, sin cambios. Resto sin variaciones.